Tomografía computada de tórax

Descripción de hallazgos:
Vía aérea central permeable. Estructuras vasculares mediastínicas de trayecto y calibre normales. No se observa linfonodos mediastínicos aumentados de tamaño. Corazón de tamaño normal. Pericardio fino. Fractura de la tercera y cuarta costilla derecha, sin engrosamiento significativo, con callo óseo en formación. No se observa neumotórax ni derrame pleural. No se observa foco de condensación pulmonar.

Impresión:
Fracturas costales a derecha sin desplazamiento significativo.